Descripción de hallazgos:
Árbol tráqueo-bronquial principal permeable. Focos de condensación bilaterales, de predominio periférico bibasal, mayores a izquierda, algunos marginados por tenues opacidades en vidrio esmerilado, asociadas a bandas parenquimatosas bibasales. No se observan nódulos sospechosos. Superficies pleurales y pericardio sin alteraciones. No se observa derrame pleural. Corazón de tamaño normal. Grandes vasos mediastínicos de trayecto y calibre normales. Leve ateromatosis cálcica en el arco aórtico. Adenopatías subcarinales, subaórticos, hiliar izquierda y en la cadena mamaria izquierda, de hasta 12 mm. No se observan lesiones de carácter agresivo uréteres en el esqueleto torácico. Leve espondilosis dorsal. Adenopatía del hilio hepático de 11 mm.

Impresión diagnóstica:
Hallazgos compatibles con neumonía multifocal altamente sugerentes de COVID-19, con signos de organización. Adenopatías mediastínicas e hiliares. Leve ateromatosis cálcica aórtica. Leve espondilosis dorsal.